Tomografía computada de tórax
Hallazgos: Árbol tráqueo-bronquial principal permeable. Múltiples focos de vidrio esmerilado en parche bilateral, con focos de condensación en el lóbulo medio, periféricos, que no estaban presentes en estudio previo. Engrosamiento de septos interlobulillares adyacente al foco de condensación medial del lóbulo medio, de contorno liso. En el segmento lateral basal del lóbulo inferior derecho, ha aparecido un nódulo solido de bordes bien definidos de hasta 14 mm (imagen 134) con tenue halo de vidrio esmerilado que puede corresponder a implante secundario. Leve a moderado derrame pleural derecho. Derrame pleural marginal izquierdo. Superficie del pericardio sin lesiones Corazón de tamaño normal. Grandes vasos mediastínicos de calibre y trayecto normales, permeables. Han aparecido adenopatías mediastínicas distribuidos en los segmentos; paratraqueal inferior derecho, hiliar bilaterales y subcarinales, el mayor de ellos paratraqueal derecha de 17 mm en el eje menor. Linfonodos paracardíaco levemente aumentados de tamaño, de hasta 7 mm. Adenopatía la cadena mamaria derecha se Esqueleto torácico sin lesiones infiltrativas evidentes.
Impresión diagnóstica: Las lesiones pulmonares descritas pueden estar en contexto de un cuadro inflamatorio - infeccioso. Podría corresponder también a un compromiso secundario atípico. Adenopatías mediastínicas e hiliares, de la cadena mamaria derecha y paracardiacas. Leve a moderado derrame pleural derecho Se sugiere controlar en 4 semanas.